Informe de TC de tórax
Hallazgos: Se ha instalado una endoprótesis, que cubre desde el arco aórtico hasta el tercio medio de la aorta descendente, observando elementos protésicos continuos. La aorta descendente es de calibre normal, sin observar elementos de disección ni hematoma mural. A nivel del arco la carótida derecha se originan en conjunto con la carótida común izquierda, observando tronco común amplio, sin embargo el origen de la carótida común derecha presenta estenosis severa y està acodado, lo que no se observaba en estudio previo, si bien no se demuestra disección ni hematoma de este vaso el cual presenta buen flujo hacia distal. La carótida común izquierda y ambas arterias vertebrales se observan permeables, al igual que ambas arterias subclavias, sin evidencia de disección en lo examinado. Leve estenosis del origen de la carótida común izquierda. El segmento visible de la aorta descendente presenta un mayor calibre del lumen verdadero, y un flujo enlentecido en el lumen falso, el cual presenta incipiente trombosis respecto a estudio pre operatorio. No se observa derrame pericárdico. Derrame pleural bilateral, de leve cuantía. Atelectasia pasiva basal posterior de ambos lóbulos inferiores. Pulmones poco insuflados. Vía aérea central permeable. En las imágenes obtenidas a nivel del abdomen superior se observa una menor impregnación del parénquima cortical del riñón derecho, nótese que la arteria renal derecha nace desde el lumen falso.
Impresión: Control de disección aórtica tratada con endoprótesis, en que no se demuestra evidencias de disección ni hematoma mural de la aorta ascendente. Estenosis del origen de la carótida común derecha, aunque con buena representación del vaso hacia distal. Isquemia renal derecha.